Tomografía computada de tórax

Hallazgos:
Árbol traqueo bronquial principal permeable. Se han resuelto completamente las imágenes de condensación del pulmón derecho. No han aparecido nuevos focos de condensación. Opacidad en banda periférica en el lóbulo inferior derecho, de aspecto residual. Trazas de enfisema centrolobulillar. Nódulo subpleural calcificado parcialmente de 3 mm (imagen 92) en segmento posterior del LSD y nódulo completamente calcificado basal izquierdo, benignos. No se observa nódulos pulmonares de aspecto sospechoso. No se observa derrame pleural. Corazón de tamaño normal, pericardio fino. Ateromatosis coronaria Grandes vasos mediastínicos de trayectos y calibres conservados. Ateromatosis en aorta descendente y porciones visibles de aorta abdominal. No se observan linfonodos hiliares ni mediastínicos aumentados de tamaño. No se observan lesiones óseas destructivas. Pequeña hernia hiatal por deslizamiento y pequeñas hernias diafragmáticas posteriores bilaterales de contenido graso.

Impresión diagnóstica:
Resolución completar de las condensaciones derechas. Ateromatosis aórtica y coronaria. Hernia hiatal.